Antecedentes clínicos:
Tabaquismo.

Hallazgos:
Tráquea y bronquios permeables. No se observan focos de condensación o nódulos mayores de 3 mm. Superficies pleurales normales. Aorta torácica y arteria pulmonar de calibre conservado. Corazón de tamaño normal. No se observan adenopatías hiliares o mediastínicas. Leve cantidad de líquido pericárdico. Hernia hiatal por deslizamiento con ascenso del fondo gástrico y la unión gastroesofágica. Estructura ósea sin lesiones destructivas o infiltrativas.

Impresión:
Hernia hiatal.